Informe de TC de tórax

Hallazgos:
Vía aérea principal permeable. Bronquiectasias cilíndricas e impactación mucosa del lóbulo superior derecho. No se observan focos de condensación. Se obsevan dos nódulos pulmonares sólidos, de 5 mm en el tercio superior del LID y de 4 mm basal derecho, de aspecto indeterminado, además otros pequeños nódulos pulmonares con aspecto de impactación mucosa, otros de forma poligonal, sugerentes de linfonodos intrapulmonares. Leve enfisema centro lobulillar y paraseptal. No se observa derrame pleural. Grandes vasos mediastínicos de trayecto normales. Ateromatosis parcialmente calcificada de aorta y arterias coronarias. Arteria pulmonar aumentada de calibre mide 35 mm de diámetro. Corazón de tamaño normal. Leve derrame pericárdico. No se observa linfonodos mediastínicos aumentados de tamaño. Esófago de calibre normal. En su aspecto distal se observan várices esofágicas. En cortes de abdomen se identifica hígado pequeño de contornos nodulares, vena porta aumentada de calibre, circulación colateral peri-gástrica, peri-esofágica y ascitis. No se observa alteraciones de esqueleto óseo.

Impresión:
Examen sin evidencias de enfermedad pulmonar difusa. Bronquiectasias cilíndricas e impactación mucosa de vía aérea periférica del lóbulo superior derecho. Dilatación de arteria pulmonar y derrame pericárdico sugerente de hipertensión pulmonar. Enfisema paraseptal y centro lobulillar. Nódulos pulmonares de naturaleza indeterminada. Ateromatosis aorto coronaria. Signos de daño hepático crónico e hipertensión portal.